Tomografía computada de tórax
Hallazgos: Artefacto de movimiento y paciente en inspiración parcial. lo que degrada la calidad de la imagen. Persiste sin cambios extenso enfisema con bulas apicales, sin cambios, respecto a estudio previo. Persiste masa cavitada, periférica del lobulo inferior derecho, ha aumentado su diámetro mayor a 61 mm (previamente de 57 mm), y el grosor de su pared, la que actualmente mide 13 mm. Persisten nódulos satélites adyacentes descritos a la masa descrita en estudio previo, parcialmente visualizados debido a atelectasia pasiva en el contexto de derrame pleural. Aumento de tamaño y aparicion de algunos nódulos en otros lóbulos, por ejemplo en el lóbulo inferior izquierdo, adyacente a cisura mayor, nódulo que anteriormente medía 3 mm, actualmente mide 6 mm (imagen 103) y otros en lóbulo medio, una que aumentó y otra que no estaba anteriormente de hasta 6 mm (imagen 86). Además en lóbulo inferior izquierdo (imagen 101) 7 mm, no presente en estudio previo. Derrame pleural leve bilateral de mayor cuantia a derecha. Pericardio sin alteraciones. Corazón de tamaño normal. Calcificaciones parietales aórticas, coronaria izquierda y de anillo aórtico. Grandes vasos mediastínicos de trayecto y calibre conservado. Ateromatosis de troncos supra aórticos. Extensa adenopatías confluentes con necrosis parcial cervicales inferiores, mediastínicas hiliares bilaterales, . Las hiliares y mediastínicas han mantenido estable, la cervical inferior izquierda ha aumentado a 33 mm en su diámetro mayor, actualmente medía 24 mm. La masa de adenopatías subcarinal se ha mantenido estable. En la región supraclavicular derecha se observa invasión de la vena subclavia y tronco venoso derecho por la masa de adenopatías adyacente, tronco venoso izquierdo y vena cava superior permeables. Existe circulación colateral venosa por la pared torácica derecha. Esqueleto torácico sin lesiones destructivas. Signos de daño hepático crónico, asociado a hipertensión portal, en aumento de la ascitis.
Impresión: Extenso conglomerado de adenopatías cervicales inferiores, y en múltiples compartimentos del mediastino con características de diseminación neoplásica. Invasión neoplásica de la vena subclavia y tronco venoso derecho. Masa pulmonar cavitada del lóbulo inferior derecho, la que ha aumentado de tamaño y grosor de su pared, lo que sugiere etiología neoplásica. Crecimiento de múltiples nódulos pulmonares , observando algunos nódulos nuevos. Resto sin cambios.